TC de tórax

Hallazgos:
Examen técnicamente adecuado, con buena opacificación de la arteria pulmonar y sus ramas. No se observan defectos de llene en el árbol arterial pulmonar compatibles con trombos. Tronco de la arteria pulmonar de 24 mm de diámetro. Cámaras cardiacas de tamaño conservado, con relación VD/VI < 1. Dispositivo Amplatzer en tabique interauricular. Grandes vasos mediastínicos sin alteraciones. No se observan linfonodos mediastínicos aumentados de tamaño. Superficies pleurales y pericardio sin alteraciones. Vía aérea principal permeable. No se identifican focos de condensación ni nódulos pulmonares sospechosos. Tornillos de osteosíntesis escapulares derechos.

Impresión:
Examen sin evidencia de tromboembolismo pulmonar.